Informe de TC de tórax
Descripción de hallazgos: Examen técnicamente adecuado, con buena opacificación de la arteria pulmonar y sus ramas. Defecto de llene central de la rama para el segmento basal posterior del lóbulo inferior derecho. No se observa otros defectos de llene en el árbol arterial pulmonar. Tronco de la arteria pulmonar de 23 mm de diámetro. Cámaras cardiacas de tamaño conservado, con relación VD/VI < 1. Grandes vasos mediastínicos de calibre normal, con leve ateromatosis aórtica. No se observa linfonodos mediastínicos aumentados de tamaño. Adenopatías hiliares pulmonares izquierdas de hasta 8 mm en su eje corto. Linfonodos prevascular de 8 mm, inespecífico. Superficies pleurales y pericárdica sin alteraciones. No se observa derrame pleural. Árbol traqueo-bronquial principal permeable, con leve engrosamiento difuso de las paredes bronquiales. Pulmones sin imágenes de condensación, con algunas opacidades reticulares y atelectasias subsegmentarias de aspecto hipoventilatorio. Pequeño quiste pulmonar de 16 mm basal izquierdo. Nódulo sólido de 6 mm en el segmento basal posterior del lóbulo inferior izquierdo. Algunos pequeños nódulos pulmonares bilaterales calcificados, benignos. Esqueleto torácico sin lesiones destructivas ni infiltrativas evidente. Pequeño hemangioma de cuerpo vertebral T11. Clips quirúrgicos en el lecho vesicular.
Impresión: Tromboembolismo pulmonar de rama segmentaria basal posterior derecha, sin signos de sobrecarga ventricular ni repercusión parenquimatosa. Nódulo pulmonar basal izquierdo, de naturaleza indeterminada. Adenopatías hiliares izquierdas, inespecíficas. Leve ateromatosis aórtica.